Informe de TC de tórax
Descripción de hallazgos: Tráquea y bronquios principales permeables. Pequeño foco periférico de condensación en el segmento anterior del lóbulo superior izquierdo, sin cambios. Engrosamiento septal y bandas parenquimatosas retráctiles bibasales, mayor a izquierda, de similar cuantía, puede reflejar cambios post tratamiento. No se observa focos de condensación ni nódulos pulmonares sospechosos. No se observa derrame pleural. Mínima cantidad de derrame pericárdico. Corazón de tamaño normal. Grandes vasos mediastínicos de trayecto y calibre normales. Disminución del tamaño de los linfonodos mediastínicos, el mayor mide 10 mm paratraqueal inferior izquierdo. Ya no se observa adenopatías en la cadena mamaria interna derecha. Catéter con reservorio de quimioterapia pectoral derecho con extremo distal en vena cava superior. Tenues lesiones escleróticas vertebrales dorsales y en el esternón, sin cambios respecto a estudio de Abril, sin embargo, son significativamente menos evidentes que en estudio de 2018. No han aparecido nuevas lesiones óseas. Nódulo sólido mamario derecho de 10 mm, sin cambios.